TC de tórax

Descripción de hallazgos:
Examen limitado por artefacto de movimiento. Árbol traqueo-bronquial principal permeable. No se identifica imágenes de condensación ni nódulos sospechosos. Atelectasias subsegmentarias bibasales, mayor derecha. Superficies pleurales y pericardio sin alteraciones. Corazón de tamaño normal. Grandes vasos mediastínicos de trayecto y calibre normales. No se observan linfonodos mediastínicos aumentados de tamaño. Fractura antigua del cuerpo esternal. Resto del esqueleto torácico sin lesiones traumáticas ni infiltrativas evidentes.

Impresión:
Atelectasias subsegmentarias bibasales, mayor derecha.